Tomografía computada de tórax
Hallazgos: Árbol traqueo-bronquial principal permeable. Escasas secreciones mucosas en tráquea. Pulmones sin imágenes de condensación ni nódulos sospechosos. Leve enfisema paraseptal y centrolobulillar de predominio en lóbulos superiores. Leve aumento de la densidad pulmonar en vidrio esmerilado de predominio en lóbulos superiores, asociado a engrosamiento liso de septos interlobulillares, que puede reflejar edema intersticial. Atelectasias parciales bibasales. Moderado derrame pleural, mayor a derecha. Corazón aumentado de tamaño a expensas de aurícula izquierda. No se observa derrame pericárdico. Tronco de la arteria pulmonar aumentado de calibre, mide 32 mm. Restantes vasos mediastínicos de calibre y tamaño normales. Ateromatosis calcificada aórtica y de vasos supraaórticos. No se observa linfonodos mediastínicos aumentados de tamaño. Esqueleto torácico sin lesiones traumáticas ni infiltrativas. Escoliosis dorsal de convexidad derecha.
Impresión diagnóstica: Leve enfisema pulmonar, signos de edema intersticial. Moderado derrame pleural bilateral. Cardiomegalia. Signos de hipertensión pulmonar. Ateromatosis aórtica.